Hallazgos: Árbol tráqueo-bronquial principal permeable. Foco de densidad pulmonar en vidrio esmerilado en el segmento anterior del lóbulo superior izquierdo Nódulos sólidos bilaterales (al menos 8) de hasta 4 mm, el de mayor tamaño y mejor definido en el segmento posterior del LID. Pulmones sin imágenes de condensación. No se observa derrame pleural. No se observa linfonodos mediastínicos aumentados de tamaño. Corazón de tamaño normal. Grandes vasos mediastínicos de trayecto y calibre normal. Deformidad de los arcos anteriores de las costillas 1 a 4 a derecha y 3 a 4 a izquierda, que podrían corresponder a fracturas antiguas consolidadas.
Impresión: Pequeños nódulos sólidos pulmonares bilaterales de naturaleza indeterminada.